Informe de TC de tórax
Hallazgos: Arbol tráqueo-bronquial principal permeable. Pulmones bien insuflados, sin condensaciones. Mínimo enfisema paraseptal apical y algunas opacidades reticulares subpleurales en lóbulos inferiores, con aspecto de discreta bronquiolitis asociada a fibrosis. No se observan nódulos pulmonares mayores a 4 mm. Superficies pleurales y pericardio sin alteraciones. Corazón de tamaño normal. Grandes vasos mediastínicos de trayecto y calibre normales. Tenues placas calcificadas en el arco aórtico. El tronco de la arteria pulmonar mide 23 mm, la aorta ascendente 29 mm y la aorta descendente 22 mm. Se observan linfonodos mediastínicos , menores a 10 mm. y no confluentes. No se observan lesiones óseas destructivas en el esqueleto torácico.
Impresión diagnóstica: Mínimo enfisema pulmonar, con discretas alteraciones insterticiales asociadas atribuibles al habito tabaquico. Incipiente ateromatosis calcificada aórtica.